Hallazgos:
Tráquea y bronquios permeables. Parénquima pulmonar sin focos de condensación ni nódulos sospechosos. No se observa derrame pleural. Aorta torácica de trayecto y calibre conservado. Tronco de la arteria pulmonar levemente aumentada de calibre, mide 30 mm. Corazón de tamaño normal. La relación VD - VI es menor de 1. Engrosamiento pericárdico de contorno liso y bien definido, de hasta 5 mm, con evidencia de moderada captación de medio de contraste. No se observan calcificaciones. No hay derrame pericárdico en este control. Linfonodos mediastínicos de tamaño normal. No se observan adenopatías hiliares. En la región cervical inferior derecha se observa un nódulo de 11 mm en el eje menor, que corresponde a una adenopatía o un nódulo tiroideo ectópico. No se observan adenopatías supraclaviculares y/o axilares. Estructura ósea sin lesiones.

Impresión diagnóstica:
Hallazgos concordantes con moderada pericarditis. Nódulo cervical inferior derecho podría corresponder a una adenopatía o a una lesión tiroidea.